TC de tórax
Hallazgos: Traquea y bronquios principales permeables. Enfisema paraseptal de predominio en ambos lóbulos superiores. Extenso vidrio esmerilado en la periferia de ambos lóbulos inferiores, lóbulo medio y língula, con algunos pequeños quistes en su espesor. Múltiples nódulos pulmonares bilaterales, de predominio basales, que miden hasta 8 mm, sin cambios. Superficies pleurales lisas, sin derrame. Grandes vasos mediastínicos de trayecto y calibre conservado. Placas calcificadas de ateroma en aorta torácica, ramas supraaorticas y arterias coronarias. Corazón de tamaño normal. Pericardio sin alteraciones. No observo linfonodos mediastínicos ni hilares mayores de 10mm.
Impresión: Nódulos pulmonares sólidos bilaterales, sin cambios con respecto a examen de enero 2013. Enfisema de predominio paraseptal, asociado a signos de neumonia intersticial descamativa.